Tomografía computada de tórax
Hallazgos: Tráquea y bronquios permeables, de calibre conservado. El parénquima pulmonar de estructura normal, sin focos de condensación ni nódulos sospechosos. No se observa derrame pleural. Grandes vasos de trayecto y calibre conservado. Corazón de tamaño normal. Pericardio sin alteraciones. Linfonodos hiliares y mediastínicos de tamaño normal, sin cambios al comparar con estudio previo. Linfonodos axilares prominentes, con conservación de su hilio adiposo normal.
Impresión diagnóstica: Examen sin hallazgos sugerentes de diseminación secundaria en el tórax.